INFORME DE TC DE TÓRAX

DESCRIPCIÓN DE HALLAZGOS:
Examen con artefacto de movimiento respiratorio, particularmente en las regiones basales que dificulta la interpretación. No se observan defectos de llene que sugieran trombos. Tronco de la arteria pulmonar de 26 mm de diámetro. Cámaras cardiacas de tamaño conservado, con relación VD/VI < 1. Grandes vasos sin alteraciones. Adenopatías submandibulares, cervicales y axilares, algunas redondeadas, de hasta 18 mm de diámetro corto. Adenopatías de 7 mm en ambas cadenas mamarias internas. Adenopatías paratraqueales superiores izquierdas e inferiores bilaterales, prevertebrales, paraaórticas, subcarinales, e hiliares bilaterales, de hasta 14 mm de diámetro. Adenopatía epipericárdica de 5 mm de diámetro. Adenopatías en tronco celíaco y en hilio hepático de hasta 20 mm de diámetro. Superficies pleurales y pericardio sin alteraciones. Árbol traqueo-bronquial principal permeable. Múltiples focos de vidrio esmerilado en parches, de distribución periférica y peribroncovascular. Focos de condensación periféricos hacia las bases, asociado a algunas bandas subpleurales y áreas de respeto subpleural, con disminución de volumen de ambos lóbulos inferiores, discreta dilatación y distorsión de las estructuras vasculares. Imagen quística de 6 mm en segmento superior de lóbulo inferior derecho. Esqueleto torácico sin lesiones de aspecto agresivo. Cambios degenerativos de columna dorsal. Esplenomegalia.

IMPRESIÓN:
Sin evidencias de TEP. Focos de condensación y vidrio esmerilado multifocales, compatibles con patrón típico para neumonía por COVID 19. Adenopatías cervicales, axilares, mediastínicas y abdominales, concordantes con el antecedente de LMC. Esplenomegalia.